Descripción de hallazgos: Se obtuvo una adecuada representación del territorio arterial pulmonar con la inyección del contraste endovenoso. En el presente control se observa el tronco de la arteria pulmonar de calibre normal, y que no presenta defectos de llene que sugieran la presencia de trombos, tampoco se observan ramas ocluida o estenóticas. Banda fibrosa apical izquierda. La aorta torácica es de calibre y grosor parietal normal, llama la atención discreto engrosamiento y algunas calcificaciones en los velos de la válvula aórtica. Corazón de tamaño conservado, moderado derrame pericàrdico distribuido hacia inferior, con un realce normal de las hojas del pericardio. Los troncos supraaórticos presentan origen convencional, existiendo un moderado engrosamiento parietal de ellos, y una oclusión de la arteria subclavia izquierda a nivel de su origen en un trayecto corto de unos 2 cm, posterior a lo cual presenta adecuada representación con el medio de contraste, presumiblemente por flujo reverso desde la arteria vertebral que se ve permeable. Arteria subclavia derecha presenta irregularidad parietal con moderada estenosis de su tercio medio, con buen flujo hacia distal. El corazón es de tamaño normal. Escasa representación de la vena yugular interna y la confluencia yugulo-subclavia derechas, con aspecto de trombosis antigua, con colaterales venosas drenando hacia la vena cava superior. Tronco venoso izquierdo y vena yugular interna izquierda permeables. Se ha resuelto el derrame pleural derecho persistiendo solo un fina lámina de derrame a ese lado. La vía aérea central se ve permeable, los pulmones bien insuflados, con secuela retráctil en el lóbulo superior izquierdo. No se observa neumotórax.
Impresión: Trombosis antigua arterial del origen de la arteria subclavia izquierda, e irregularidad de la pared de la arteria subclavia derecha, hallazgos que pudieran estar en contexto de cambios post radioterapia, correlacionar con antecedentes. Trombosis antigua no repermeabilizada y con colaterales venosas de la vena yugular interna derecha y el tronco venoso derecho. Disminución del derrame pleural y del derrame pericárdico, con respecto a estudio previo. Signos de incipiente esclerosis de la válvula aórtica. No hay evidencia de tromboembolismo pulmonar actual.